TC de tórax

Hallazgos:
Se logra adecuado contraste a nivel de arteria pulmonar y ramas segmentarias. No se observan defectos de llene sugerentes de trombos. Arteria pulmonar a nivel de la bifurcación de calibre normal. Cámaras cardiacas de tamaño normal, sin desviación de septo y con relación VD/VI menor a 1. Árbol tráqueo-bronquial principal permeable. Grandes vasos mediastínicos de trayecto y calibre normal. Pulmones poco insuflados, con imágenes de condensación bilaterales bibasales, mayor a izquierda, de aspecto atelectásico. Leve enfisema paraseptal y centrilobulillar. Leve neumotórax a derecha. Moderado derrame pleural izquierdo y leve a derecha. No se observa linfonodos mediastínicos aumentados de tamaño. Catéter yugular derecho con extremo distal en VCS. Sonda enteral con extremo distal en esófago distal.

Impresión diagnóstica:
Examen negativo para tromboembolismo pulmonar. Leve neumotórax derecho. Moderado derrame pleural izquierdo y leve a derecha, ascoiado a focos de condensación bilaterales bibasales, de aspecto atelectásico. Leve enfisema paraseptal y centrilobulillar